INFORME DE TC DE TÓRAX
HALLAZGOS: Árbol traqueo bronquial principal permeable. Atelectasias subsegmentarias en língula, lóbulo medio y ambos lóbulos inferiores. No se observan focos de condensación. Nódulos subsólidos de 4 mm (imagen 27) del segmento ápico posterior del lóbulo superior izquierdo y de 6 y 3 mm también subsólidos (imagen 46) en el segmento apical del lóbulo superior derecho. Engrosamiento e hiperhemia del diafragma derecho , asociado a atelectasia basal del lóbulo medio e inferior. Grandes vasos mediastínicos de calibre y trayecto conservado. Corazón aumentado de tamaño, a expensas de cavidades derechas, ventrículo derecho mide hasta 57 mm. Adenopatías mediastínicas, en grupo subcarinal miden hasta 21 mm, además se observan otras adenopatías hiliares bilaterales. Lesión esclerótica en la cabeza humeral izquierda de 10 mm, de bordes levemente espiculados, puede corresponder a un islote de condensación. No observo lesiones óseas de aspecto agresivo.
IMPRESIÓN DIAGNÓSTICA: Nódulos pulmonares bilaterales de naturaleza indeterminada, de menor tamaño que en estudio previo según informe disponible. Engrosamiento diafragmático derecho. Cardiomegalia. Adenopatías mediastínicas.